Informe de TC de tórax

Hallazgos:
Árbol tráqueo-bronquial principal permeable. Grandes vasos mediastínicos de trayecto y calibre normal. Calcificaciones parietales de la aorta torácica, origen de vasos cervicales y arterias coronarias. Pulmones bien insuflados, sin sombras de condensación. Opacidades en vidrio esmerilado en zona subpleural con opacidades lineales subpleurales y algunos septos interlobulillares que predomina en el aspecto posterior de ambos lóbulos inferiores. Bronquiectasias y bronquioloectasias por tracción no muy destacadas, que también predominan en las regiones inferiores. Enfisema asociado a algunas imágenes quísticas de hasta 1.5 cms de diámetro. Nódulo de 6 mm en el lóbulo medio. Nódulo de 6 mm en el segmento lateral del lóbulo inferior izquierdo y otro de similar tamaño, más inferior en este mismo segmento. Dos pequeños nódulos en el lóbulo superior izquierdo de 2 mm. No se observa derrame pleural. Linfonodos mediastínicos levemente aumentados de tamaño. Corazón de tamaño normal.

Impresión:
Signos de enfermedad pulmonar intersticial con signos de fibrosis, sin patrón típico de neumonia intersticial usual. Nódulos pulmonares de aspecto tomográfico indeterminado. Se sugiere control en 6 meses. Enfisema pulmonar.